Tomografía computada de tórax
Descripción de hallazgos: Persiste defecto de llene a nivel de la arteria pulmonar principal derecha, con extensión a sus ramas segmentarias, algunas de las cuales presentan recanalización parcial. El tronco anterior de la rama derecha persiste completamente obstruido. A izquierda también continua compromiso de ramas segmentarias. Árbol traqueo bronquial principal permeable. Derrame pleural bilateral, mayor a derecha, levemente de menor cuantía que en examen previo. A derecha se asocia con fenómenos atelectásicos pasivos. Dilatación aneurismática de aorta ascendente, descrita en examen previo, sin variaciones significativas. Relación VD/VI mayor de 1. No observo linfonodos mediastínicos aumentados de tamaño.
Impresión: TEP bilateral, sin cambios significativos con respecto a examen previo. Aneurisma de aorta ascendente. Derrame pleural bilateral, mayor a derecha, de leve menor cuantía que en examen previo.